Hallazgos:
Pulmón derecho hipoinsuflado, secundario a escoliosis importante. Pulmón izquierdo con hiperinsuflación compensatoria Árbol tráqueo-bronquial principal permeable. Bronquios segmentarios y subsegmentarios de lóbulos medios e inferior derecho ocupados por secreción mucosa. Engrosamiento de pared bronquial mayor en el LID. No se observan cuerpos extraños en la vía aérea. Secreciones mucosas en bronquio de los lóbulos medio e inferior derecho. Lóbulo medio con opacidades en vidrio esmerilado. Condensación en segmento basal posterior y basal lateral del lóbulo inferior derecho. Derrame pleural laminar asociado. Sin focos de necrosis evidente. Bronquio lingular dilatado con impactación mucosa distal. Grandes vasos mediastínicos de trayecto y calibre normal. Calcificaciones parietales en aorta. No se observa linfonodos mediastínicos aumentados de tamaño. Corazón de tamaño normal.

Impresión:
No se observan imágenes sospechosas de cuerpo extraño en vía aérea. Foco de condensación en el lóbulo inferior derecho. Signos inflamatorios bronquiales basales derechos.